Hallazgos: Árbol tráqueo-bronquial principal permeable. Leve engrosamiento de las paredes bronquiales bilateral. Pulmones sin imágenes de condensación ni nódulos mayores de 4 mm. Leve derrame pleural bilateral. Corazón de tamaño normal. Grandes vasos mediastínicos de trayecto y calibre normal. Calcificaciones en arterias coronarias. No se observa linfonodos mediastínicos aumentados de tamaño. Pequeña hernia hiatal por deslizamiento. Estructuras vasculares dilatadas en relación con el esófago distal, compatibles con várices (antecedentes de DHC).
Impresión: Leve derrame pleural bilateral. Ateromatosis coronaria.